Hallazgos:
Vía aérea principal permeable. Escasas secreciones traqueales. Nódulos descritos en estudio previo sin cambios. Pequeños granulomas calcificados. No se observan focos de condensación. La imagen de dilatación bronquial focal periférica con una opacidad nodular peribronquial de 9 mm en segmento anterior de lóbulo inferior derecho, tampoco muestra cambios significativos.. No se observa derrame pleural ni pericárdico. Corazón de tamaño normal. Calcificación de arterias coronarias. Grandes vasos mediastínicos de calibre normal. Ateromatosis del arco aórtico y aorta descendente. Marcapasos y sus electrodos sin cambios. No se observan linfonodos mediastínicos mayores de 10 mm. Pequeños linfonodos retrocrurales de hasta 6 mm, sin cambios respecto a estudio previo. Esqueleto torácico sin lesiones traumáticas ni destructivas evidente. Sonda enteral avanzada al abdomen. Tubo de drenaje de la vía biliar extrahepática.

Impresión:
Nódulos pulmonares estables, de naturaleza indeterminada. Resto sin cambios.